Hallazgos:
Árbol tráqueo-bronquial principal permeable. Pulmones bien insuflados, sin focos de condensación. Nódulo subpleural de 3 mm en el segmento apical del lóbulo superior derecho. No se observa derrame pleural ni neumotorax. No se observa linfonodos mediastínicos aumentados de tamaño. Corazón de tamaño normal. Grandes vasos mediastínicos de trayecto y calibre normal.

Impresión diagnóstica:
Pequeño nódulo en lóbulo superior derecho de naturaleza indeterminada. Resto del examen sin hallazgos de significado patológico específico.